TC de tórax

Hallazgos:
Examen técnicamente adecuado, con buena opacificación de la arteria pulmonar y sus ramas. No se observan defectos de llene en el árbol arterial pulmonar compatibles con trombos. Tronco de la arteria pulmonar de 22 mm de diámetro. Cámaras cardiacas de tamaño conservado, con relación VD/VI < 1. Grandes vasos mediastínicos sin alteraciones. No se observan linfonodos mediastínicos aumentados de tamaño. Superficies pleurales y pericardio sin alteraciones. Árbol traqueo-bronquial principal permeable. Pulmones adecuadamente insuflados, sin imágenes de condensación. Nódulos en vidrio esmerilado del segmento apical del LSD (imagen 64) sin cambios. Nódulo calcificado de 4 mm en segmento apical del LSD (imagen 56) sin cambios. No han aparecido nuevos nódulos. Espondilosis dorsal incipiente. Esqueleto torácico sin lesiones traumáticas ni destructivas. Reservorio de quimioterapia en región pectoral derecha con extremo distal de catéter en vena cava superior.

Impresión:
Examen sin evidencias de tromboembolismo pulmonar. Nódulos pulmonares sin cambios respecto a estudio previo.